Informe de TC de tórax

Hallazgos:
Arteria pulmonar y sus ramas lobares y segmentarias permeables, de calibre y trayecto conservados, sin imágenes intraluminales sugerentes de trombos. Mide hasta 29mm a nivel del tronco Aorta de trayecto y calibre normales Cavidades cardíacas de tamaño normal. Leve cantidad de derrame pericárdico No observo linfonodos mediastinicos aumentados de tamaño. Linfoadenopatía hiliar derecha de 18mm. Tráquea y bronquios principales permeables. Pequeñas áreas de vidrio esmerilado en lóbulo superior izquierdo. No se observa condensaciones Leve derrame pleural izquierdo. No se observa neumotórax.

Impresión:
Exámen sin signos actuales de TEP hasta ramas segmentarias. Leve derrame pericardico. Focos de vidrio esmerilado en lóbulo superior izquierdo de origen inespecífico. Leve derrame plural izquierdo. Linfoadenopatía hiliar derecha.